INFORME DE TC DE TÓRAX

HALLAZGOS:
Se logra adecuado contraste a nivel de arteria pulmonar y sus ramas segmentarias. Se identifican defectos de llene en arterias de los segmentos basales izquierdo y del segmento posterior del lóbulo superior derecho asi como en el superior del inferior derecho, areteria pulmonar derecha y descendente izquierda compatibles con trombos, en este último, se asocia a un área de condensación periférica de base pleural sugerente de infarto. Arteria pulmonar de calibre normal, mide hasta 28 mm de diámetro máximo. La relación ventrículo derecho - ventrículo izquierdo es mayor a 1. Aorta toráxica, troncos arteriales supra aorticos de calibre normales y permeables, con algunas placas de ateroma calcico parietal. Corazón de tamaño normal, sin derrame pericardico. Árbol tráqueo-bronquial principal de calibre normal y permeable. Pulmones hipoinsuflados, leve derrame pleural basal derecho. No se observa linfonodos mediastínicos mayores a 10 mm.

IMPRESIÓN:
Hallazgos compatibles con tromboembolismo pulmonar en los segmentos descritos, asociado a infarto pulmonar del segmento posterior del lóbulo superior derecho. Derrame pleural leve a derecha.